TC de tórax

Descripción de hallazgos:
La aorta ascendente se observa dilatada , alcanzando un máximo a nivel del tronco de arteria pulmonar donde mide 46 mm. La aorta descendente es tortuosa, mide 32 mm. No se observan flaps de disección, hematomas intramurales ni úlceras penetrantes. No hay placas ateromatosas ni calcificación de la zona de canulación. Las medidas de la aorta son: Plano Valvular: 20 x 26 mm Segmento Sinusal: 40 mm Unión sinotubular: 36 mm Raíz aórtica de morfología tricúspide. La arteria pulmonar mide 37 mm. Los troncos supraaórticos tienen un normal nacimiento, son permeables. Ateromatosis cálcica del cayado aórtico, coronarias, origen de ambas subclavias y aorta descendente. Corazón aumentado de tamaño, con adecuada relación ventrículo derecho y ventrículo izquierdo (menor a uno). Leve calcificación de los velos valvulares aórticos. Pericardio fino, sin derrame. Recesos pericárdicos distendidos con contenido líquido. No se observan linfonodos mediastínicos aumentados de tamaño. Vía aérea central permeable. No se observan focos de condensación, derrame pleural ni neumotórax. Finas bandas bibasales de aspecto cicatricial. Contorno nodular del lóbulo tiroideo derecho de 13 mm. En el parénquima hepático se observan imágenes nodulares hipodensas que en la fase contrastada no presentan realce significativo, compatible con quiste la mayor de ellas de 14 mm en el segmento VI. A nivel del seno renal izquierdo se observan múltiples imágenes de aspecto quístico, compatibles con quistes parapiélicos. No se demostró contacto directo de estructuras cardio vasculares mayores con la cara posterior del esternón.

Impresión:
Dilatación de la aorta ascendente. Cardiomegalia. Dilatación del tronco de la arteria pulmonar. Ateromatosis cálcica aórtica, coronaria y de troncos supraaórticos